TOMOGRAFÍA COMPUTADA DE TÓRAX

HALLAZGOS:
Árbol traqueo bronquial principal permeable. Pulmones adecuadamente insuflados, sin imágenes de condensación. Se observa nódulo sólido de 3 mm en lóbulo medio. Nódulo sólido de 4 mm, redondeado, bien delimitado, en segmento basal anteromedial del lóbulo inferior izquierdo. Nódulo de 2 mm basal lateral izquierdo. Se observan dos imágenes quísticas de aspecto enfisematoso. La primera de ellas de 10 mm en segmento apical derecho y una de 7 mm en el segmento medial del lóbulo superior derecho. Superficies pleurales y pericardio sin alteraciones. Corazón de tamaño normal. Grandes vasos mediastínicos de trayecto y calibre normal. El tronco de la arteria pulmonar mide 20 mm. No se observan linfonodos mediastínicos aumentados de tamaño. Pequeña calcificación en ventana aortopulmonar de 3 mm. Esqueleto torácico sin lesiones destructivas.

IMPRESIÓN DIAGNÓSTICA:
Pequeños nódulos pulmonares de naturaleza indeterminada.